Hallazgos:
Endoprótesis en venas yugular derecha y cava superior con su extremo distal caudal a la vena braquio-cefálica izquierda, lo que explica el intento fallido de colocación de marcapasos por acceso izquierdo. Presenta trombo que ocupa gran parte del lumen, con paso filiforme del medio de contraste, sin cambios significativos. Vía aérea principal permeable. Engrosamiento septal y del intersticio axial pulmonar bilateral, especialmente en las bases. Nódulo pulmonar alargado de 9 mm en el segmento superior del LID, sin cambios. Otros pequeños nódulos pulmonares bilaterales menores de 5 mm. Enfisema paraseptal sin cambios.. Calcificaciones densas en el parénquima pulmonar del LID y en la superficie pleural basal ipsilateral. Corazón de tamaño conservado, con aumento de grosor de las paredes del VI. Calcificaciones coronarias. Restantes vasos mediastínicos permeables. Calcificaciones parietales aórticas. Linfonodos mediastínicos e hiliares menores de 10 mm, algunos calcificados. Linfonodos axilares derechos aumentados de tamaño de hasta 12 mm. Vesícula biliar normalmente distendida, de pared fina, con cálculos calcificados de hasta 4 mm. Nódulo suprarrenal izquierdo de aproximadamente 29mm, sin cambios. No se observa el riñón derecho, riñón izquierdo disminuido de tamaño y con algunos quistes, sin cambios. Leve cantidad de líquido peritoneal perihepático. Esqueleto torácico sin lesiones infiltrativas.

Impresión:
Endoprótesis en venas yugular derecha y cava superior, parcialmente trombosada, con paso filiforme del medio de contraste, sin cambios significativos en comparación a examen previo. Signos de edema intersticial pulmonar. Colelitiasis. Leve ascitis. Nódulo suprarrenal izquierdo sin cambios. Nódulos pulmonares sin variaciones significativas.